HALLAZGOS: Artefactos de movimiento que degradan la imagen y dificultan la interpretación. Tráquea y bronquios visibles permeables. Hipoinsuflación pulmonar. Leve engrosamiento bronquial. Aumento de atenuación en vidrio esmerilado, que puede estar dado sólo por la hipoinsuflación. Bandas atelectásicas en lóbulos inferiores. Aumento de atenuación en vidrio esmerilado en regiones posteriores de los lóbulos superiores y central. Moderado derrame pleural, bilateral, simétrico. Atelectasias en los lóbulos inferiores adyacente al derrame. No se observan nódulos. Grandes vasos del mediastino de calibre normal. Arteriosclerosis aórtica y de arterias coronarias. Vía venosa con extremo en vena cava superior. No se observan adenopatías hiliares o mediastínicas. Nódulo para aórtico en mediastino anterior de 18 mm que puede corresponder a un lesión dependiente del timo.
IMPRESIÓN: Moderado derrame pleural bilateral. Focos de vidrio esmerilado de predominio central y posterior, que pueden estar en relación con edema. Arteriosclerosis aórtica y coronaria. Nódulo para aórtico que puede corresponder a una lesión dependiente del timo.